Antecedentes clínicos:
Cáncer de la unión gastroesofágica, gastrectomía total, filtración esofagoyeyunoanastomosis drenada, fiebre y alza de parámetros inflamatorios, sospecha de colección perianastomótica. Se cuenta con exámenes previos, último tomografía del 15 de enero de 2018.

Hallazgos:
Vía aérea principal permeable, con algunas secreciones en la tráquea y bronquio fuente derecho. Atelectasia parcial de lóbulo inferior izquierdo y língula. No se observa condensaciones. Derrame pleural izquierdo escaso, con densidad de agua, sin evidenciarse paso del medio contraste dado por vía oral a la cavidad pleural. Sin embargo, el tubo de drenaje ubicado al lado izquierdo de la anastomosis sí se contrasta. No se observa colecciones perianastomóticas delimitadas. Grandes vasos mediastínicos permeables y de calibre normal. Corazón de tamaño normal. Algunos linfonodos mediastínicos e hiliares izquierdos de hasta 12 mm. Sonda a través del esófago avanzada a abdomen. Esqueleto torácico sin lesiones infiltrativas. Catéter central derecho con extremo distal en vena cava superior. Líquido laminar perihepático.